TC DE TÓRAX
DESCRIPCIÓN DE HALLAZGOS: Examen técnicamente adecuado, con buena opacificación de la arteria pulmonar y sus ramas. Se identifican múltiples defectos de llene centrales y periféricos en ramas arteriales pulmonares bilaterales que forman ángulos agudos con la pared del vaso y lo expanden, sugerentes de trombosis aguda. En las arterias segmentarias para el lóbulo superior y medio e inferior derechas y subsegmentarias apical, anteroposterior, basales y língula izquierdas. Algunos defectos de llenado subsegmentarios con disminución del tamaño y vasos sugerentes de trombosis crónica. Tronco de la arteria pulmonar de 36 mm de diámetro. Cámaras cardiacas de tamaño aumentado, con relación VD/VI mayor a 1. Grandes vasos mediastínicos de trayecto habitual. Ateromatosis mixta del arco aórtico con placa ulcerada. Linfonodos mediastínicos aumentados de tamaño sub-aórticos de 19 mm. Lesión hipodensa paratraqueal superior en relación al lóbulo tiroideo derecho, que mide 45 x 20 mm en sus ejes anteroposterior y transversal respectivamente y que no desplaza la traquea significativamente. No se identifica derrame pleural. Pericardio sin alteraciones. Árbol traqueo-bronquial principal permeable. Pulmones sin imágenes de condensación. Atelectasias subsegmentarias bilaterales. Esqueleto torácico con leve acuñamiento anterior del cuerpo vertebral de T6.
IMPRESIÓN: Extenso tromboembolismo pulmonar agudo segmentario y subsegmentario bilateral, con signos de sobrecarga derecha.. Dilatación de derivada pulmonar probablemente secundaria a hipertensión pulmonar. Adenopatía mediastínica Ateromatosis aórtica difusa con placa ulcerada. Lesión hipodensa paratraqueal derecha en relación al lóbulo tiroideo. Considerar control ecográfico.